TOMOGRAFÍA COMPUTADA DE TÓRAX
HALLAZGOS: Tráquea y bronquios principales permeables. En el segmento basal lateral del lóbulo inferior izquierdo persiste un nódulo subsólido que mide 5 mm y no ha variado respeto del estudio previo. No se observa nuevos nódulos pulmonares. Opacidades hipoventilatorias subpleurales en los lóbulos inferiores que se revirtieron al adquirir en posición prono. Aorta y arteria pulmonar de calibre normales. No observo adenopatías mediastínicas. Corazón de tamaño normal. No observo derrame pericárdico ni derrame pleural.
IMPRESIÓN DIAGNÓSTICA: Nódulo subsólido del lóbulo inferior izquierdo que ha permanecido estable.